Hallazgos:
Árbol traqueo-bronquial principal permeable. Pulmones adecuadamente insuflados, con leve a moderado enfisema centrolobulillar y paraseptal bilateral, de predominio apical. En el segmento apical del LSD se identifican dos nódulos sólidos de 11 y 7mm (imágenes 30 y 36 respectivamente) Pequeña atelectasia lineal basal izquierda. Superficies pleurales y pericardio sin alteraciones. Corazón de tamaño normal. Grandes vasos mediastínicos de trayecto y calibre normales. El tronco de la arteria pulmonar mide 24mm de diámetro. No se observan linfonodos mediastínicos aumentados de tamaño. Esqueleto torácico sin lesiones de aspecto agresivo

Impresión diagnóstica:
Nódulos pulmonares sólidos, que dado el antecedente clínico se sugiere estudiar de manera dirigida. Enfisema pulmonar.